Informe de TC de tórax
Descripción de hallazgos: Adquisición en espiración y con artefacto de movimiento respiratorio. Vía aérea principal permeable, con algunos tapones mucosas distales. Respecto a tomografía previa han aparecido dos pequeñas opacidades nodulares de 11 mm de relleno alveolar en segmento apicoposterior del lóbulo superior izquierdo y otra en vidrio esmerilado en segmento anterior del lóbulo superior derecho. Atelectasias bibasales. Engrosamiento septal liso pulmonar bilateral. Aumento del derrame pleural bilateral, siendo moderado a derecha y leve a izquierda, sin signos de organización. Grandes vasos mediastínicos de calibre normal. Ateromatosis aórtica. Corazón aumentado de tamaño. No se observa derrame pericárdico. Catéter venoso central de inserción periférica derecho con extremo en aurícula derecha. Adenopatía paracardíaca derecha sin cambios. Fractura del cuerpo esternal sin cambios. Secuela de fracturas del cuerpo vertebral de de T12 y de arcos costales anteriores izquierdos, sin cambios. Resto del estudio sin cambios.
Impresión: Pequeños focos nodulares en regiones apicales, que pueden tener un origen infeccioso inflamatorio. Derrame pleural bilateral, que ha aumentado levemente. Persisten los signos de congestión pulmonar.